HALLAZGOS:
Árbol traqueo-bronquial principal permeable. Parénquima pulmonar sin imágenes de condensación ni nódulos mayores a 3 mm. Corazón de tamaño normal. No se observa derrame pericardico. Grandes vasos mediastínicos de trayecto y calibre normales. No se observan linfonodos mediastínicos aumentados de tamaño. No se observa derrame pleural Esqueleto torácico sin lesiones destructivas.

IMPRESIÓN DIAGNÓSTICA:
Examen torácico sin hallazgos patológicos.